INFORME DE TC DE TÓRAX
HALLAZGOS: Árbol tráqueo-bronquial principal permeable. Grandes vasos mediastínicos de trayecto y calibre normal. No se observan dilatación de arterias pulmonares ni evidentes signos de TEP en este examen sin técnica angiografica. Retornos venosos sistémicos normales. Pulmones sin imágenes de condensación ni nódulos. Opacidades hiopventilatorias basales izquierdas. No se observa derrame pleural. No se observa linfonodos mediastínicos aumentados de tamaño. Corazón globalmente aumentado de tamaño.
IMPRESIÓN: Cardiomegalia